Informe de TC de tórax

Descripción de hallazgos:
Examen técnicamente adecuado, con buena opacificación de la arteria pulmonar y sus ramas. No se observan defectos de llene en el árbol arterial pulmonar compatibles con trombos. Tronco de la arteria pulmonar de 27 mm de diámetro. Cámaras cardiacas de tamaño conservado, con relación VD/VI < 1. Líquido pericárdico laminar. Aorta de calibre normal. No se observan linfonodos mediastínicos aumentados de tamaño. En el mediastino anterior se observa una colección hidroaérea de aproximadamente 50 x 28 x 67 mm en sus diámetros transverso, anteroposterior y longitudinal respectivamente, con aumento de atenuación del tejido adiposo adyacente, no presente en estudio previo. Leve derrame pleural bilateral, de mayor cuantía que en examen previo, con componente intracisural bilateral. Árbol traqueo-bronquial principal permeable. Atelectasia parcial de los lóbulos inferiores y atelectasias subsegmentarias en el lóbulo superior derecho. Esqueleto torácico sin lesiones traumáticas ni infiltrativas evidentes.

Impresión:
Examen negativo para tromboembolismo pulmonar. Colección hidroaérea en mediastino anterior, sugerente de mediastinitis. Derrame pleural bilateral leve.